TC de tórax
Descripción de hallazgos: Tráquea y grandes bronquios permeables. Escasa imagen de impactación mucosa bronquial. Leves cambios fibróticos localizados y atelectasia de la base pulmonar izquierda. Cambios postquirúrgicos en esófago distal. No observo nódulos pulmonares sospechosos. Corazón y vasos mediastínicos de calibre y trayecto normal, calcificación leve de la válvula aórtica. En este estudio no contrastado no se observan adenopatías mediastínicas.
Impresión: Atelectasia basal izquierda de aspecto residual. Cambios postquirúrgicos de esófago distal. Escasa impactación mucosa bronquial, en lóbulos inferiores. Incipiente esclerosis cálcica de la válvula aórtica.